TC DE TÓRAX
HALLAZGOS: Árbol tráqueo-bronquial principal permeable. Grandes vasos mediastínicos de trayecto y calibre normal. Pulmones bien insuflados. Bandas densas de aspecto cicatricial en el segmento superior del LID, con bronquios dilatados y distorsionados en su espesor. Micronódulos centrolobulillares en vidrio esmerilado, de predominio en lóbulos superiores. No se observan nódulos mayores de 3 mm. No se observa derrame pleural. No se observa linfonodos mediastínicos aumentados de tamaño. Corazón de tamaño normal. Nódulos hipodensos, de 23 y 17 mm en el lóbulo tiroideo derecho. Linfonodos a nivel del ligamento gastrohepático. Que miden hasta 7 mm de diámetro menor. Espondilosis dorsal.
IMPRESIÓN: Lesión de aspecto cicatricial en el segmento superior del LID. Micronódulos centrolobulillares en vidrio esmerilado, que pudiesen corresponder a signos de bronquilitis respiratoria. Nódulos tiroideos derechos.